TC de tórax

Hallazgos:
Vía aérea principal permeable. Pequeños nodulos pulmonares bilaterales, estables en tamaño, algunos de ellos con aspecto de linfonodos intrapulmonares.. Superficies pleurales y pericárdica normal. Corazón de tamaño normal. Grandes vasos mediastínicos de trayecto y calibre normal. El No se observan linfonodos mediastínicos aumentados de tamaño. Esqueleto óseo sin lesiones destructivas.

Impresión diagnóstica:
Nódulos pulmonares persistentes sin cambios.